INFORME DE TC DE TÓRAX
HALLAZGOS: Árbol tráqueo-bronquial principal permeable. Grandes vasos mediastínicos de trayecto y calibre normal. Pulmones bien insuflados, aisladas opacidades centrolobulillares con configuración en árbol en brote en segmento anterior y posterior del lóbulo superior derecho y algunas opacidades de engrosamiento peribronquial en el lóbulo inferior derecho.. No se observan nódulos pulmonares. No se observa derrame pleural. No se observa linfonodos mediastínicos aumentados de tamaño. Corazón de tamaño normal. Catéter de quimioterapia con extremo distal en aurícula derecha.
IMPRESIÓN DIAGNÓSTICA: Los hallazgos descritos pueden corresponder a una bronquiolitis infecciosa.